Tomografía computada de tórax
Hallazgos: Parénquima pulmonar con algunas atelectasias segmentarias bibasales. No se identifican condensaciones ni nódulos sospechosos. Aorta torácica de calibre y trayecto conservados en todos sus segmentos. Vasos supraaórticos de normal nacimiento, sin ateromatosis. Tronco de la arteria pulmonar de calibre normal. Corazón de tamaño normal. Aorta abdominal y arterias iliacas comunes, iliacas internas e iliacas externas permeables y de calibre conservado. No se identifica ateromatosis. Tronco celiaco presenta disminución e irregularidad en su lumen en “forma de semiluna” comprometiendo entre 40 -50% de su calibre. Dicha imagen se extiende desde el ostium hacia la arteria esplénica a nivel de su hilio. La arteria gastroduodenal y hepática impresionan permeables. Arteria mesentérica superior permeable, sin áreas de estenosis ni dilataciones aneurismáticas en su recorrido. Arteria mesentérica inferior permeable. Arterias renales permeables, de calibre conservado, sin áreas de estenosis ni aneurismas. Eje porto-espleno-mesentérico y venas hepáticas permeables. Vena cava inferior y venas iliacas comunes, iliacas internas e iliacas externas permeables, de calibre y trayecto normales.
Impresión diagnóstica: Signos de disección del tronco celíaco que determinan estenosis significativa e infarto esplénico.